Hallazgos:
Artefacto de movimiento espiratorio y adquisición en espiración, que limita la evaluación de examen. Vía aérea principal permeable. Bronquio principal izquierdo colapsado, con contenido hipodenso, también hay colapso del segmento proximal de los bronquios segmentarios del lóbulo inferior derecho. Secreciones traqueales. Foco de condensación en el segmento posterior del LSD y pequeño foco de vidrio esmerilado periférico en el segmento anterior del LSD, no presentes previamente. Atelectasia de segmentos basales del LII, sin cambios. Enfisema pulmonar centroacinar y paraseptal de similar extensión. No se ha agregado derrame pleural ni pericárdico. Corazón de tamaño normal. Lesiones quísticas del mediastino anterior, conocidas, la izquierda es de mayor tamaño, mide 53 x 29 mm (previamente 45 x 29 mm), la otra sin cambios significativos. Ateromatosis cálcica aórtica y de vasos supraórticos. Prótesis metálica aórtica desde el arco hasta el tercio medio de la aorta descendente. Sin colecciones líquidas periprotésicas. Puente protésico entre arteria subclavia y carótida común izquierdas, con una acodadura en el segmento distal. Hematoma del músculo pectoral mayor izquierdo, de menor tamaño y densidad. Linfonodos mediastínicos de tamaño normal. Nódulo tiroideo derecho, conocido. No se observa lesiones óseas de aspecto agresivo. Fracturas costales anteriores 2º al 6º arco derechos y del 4º al 6to izquierdos, con signos de consolidación en evolución.

Impresión diagnóstica:
Aparición de foco de condensación y pequeño foco de vidrio esmerilado en LSD, posiblemente de origen inflamatorio - infeccioso. Colapso del bronquio, principal izquierdo de bronquios segmentarios del lóbulo inferior derecho, puede corresponder a broncomalacia. Lesiones quísticas del mediastino anterior, una de ellas de mayor tamaño. Hematoma muscular pectoral izquierdo, de menor tamaño y densidad. El resto del estudio no presenta variaciones.